TC de tórax

Descripción de hallazgos:
Pulmones escasamente insuflados. Ascenso del hemidiafragma derecho con atelectasia pasiva parcial del lóbulo medio y lóbulo inferior. Cinco nódulos pulmonares, tres a derecha que se ubican en el lóbulo superior, el mayor de ellos en el segmento anterior de 4 mm; y dos en el segmento apicoposterior del lóbulo superior izquierdo de 2 y 3 mm. No identifico neumotórax ni derrame pleural. Árbol traqueo bronquial principal permeable. Corazón de tamaño normal. No identifico linfonodos mediastínicos. Arteria pulmonar de adecuado calibre, mide 20mm., de diámetro previo a su bifurcación. Tras la administración de medio de contraste se identifican múltiples defectos de llene en las ramas segmentarias del lóbulo inferior izquierdo y en el segmento posterior del lóbulo inferior derecho, compatible con tromboembolismo pulmonar, lo que se hace evidente en tomografía de abdomen. Linfonodo paracardiaco, de la cadena mamaria izquierda y periesofágico aumentados de tamaño.

Impresión:
Tromboembolismo pulmonar de ramas segmentarias de los lóbulos inferiores, sin signos de sobrecarga de ventrículo derecho. Nódulos pulmonares de naturaleza indeterminada..